TOMOGRAFÍA COMPUTADA DE TÓRAX
HALLAZGOS: Aorta de configuración y calibre normal mide 2,9 cm. en la aorta ascendente y 2,8 en la descendente, medido a nivel de la bifurcación de la arteria pulmonar. Corazón aumentado de tamaño a expensas principalmente del ventrículo izquierdo. Ateromatosis aórtica y de arterias coronarias. Las arterias coronarias derecha e izquierda nacen de sus valvas respectivas. No se observa linfonodos hiliares o mediastínicos aumentados de tamaño. Traquea y bronquios principales permeables y de calibre normal. Enfisema pulmonar de predominio centrolobulillar, mayor en las regiones superiores de ambos pulmones. Nódulo de 5 mm. en el segmento anterior del lóbulo superior derecho, no calcificado. Granulomas calcificados. Superficies pleurales normales.
IMPRESIÓN: Ateromatosis aórtica y de arterias coronarias. Nódulo pulmonar en el lóbulo superior derecho de aspecto indeterminado. Enfisema pulmonar.